Hallazgos: Árbol tráqueo-bronquial principal permeable. No se observa signos de condensación ni derrame pleural. Superficies pleurales pericárdicas sin alteraciones. Corazón de tamaño normal. Grandes vasos mediastínicos de trayecto y calibre normales. No se observa linfonodos mediastínicos aumetnados de tamaño. Esqueleto torácico sin lesiones óseas traumáticas ni destructivas. Banda atelectásica en la língula y en el segmento medial del lóbulo medio. Se aprecia pequeño nódulo de 2 mm en el segmento basal posterior del lóbulo derecho (imagen 90). Opacidad alargada de aspecto benigno en la base izquierda. Ambas estaban presentes en tomografía del año 2012 y no tienen cambios.
Impresión: Nódulo del lóbulo inferior derecho, de aspecto benigno. Atelectasias subsegmentarias bilaterales.